Tomografía computada de tórax
Hallazgos: Árbol traqueobronquial principal permeable. No se observan focos de condensación. Se identifican al menos 15 nódulos sólidos pulmonares bilaterales de hasta 11 mm, no presentes en estudio previo. No se identifica derrame pleural ni pericárdico. Engrosamientos nodulares focales de la pleura bilateral. Corazón de tamaño normal. Grandes vasos mediastínicos de calibre y trayecto conservado. Ateromatosis del arco aórtico y aorta descendente. Adenopatía supraclavicular derecha de 32 mm de eje corto. Adenopatías paratraqueales altas y bajas bilaterales, subcarinales, retrocrurales, para aórticas, subaórticas e hiliares bilaterales, algunas de ellas formando conglomerados. Numerosas lesiones óseas escleróticas en los cuerpos vertebrales de C7, T3, T6, T10, L3, en algunos de sus elementos posteriores, manubrio esternal, ambas clavículas y costillas bilaterales.
Impresión: Numerosos nódulos sólidos pulmonares bilaterales sugerentes de compromiso metastásico. Adenopatías mediastínicas. Lesiones óseas osteoblásticas, de origen metastásico. Ateromatosis aórtica